TC de tórax
Hallazgos: Examen técnicamente adecuado, con buena opacificación de la arteria pulmonar y sus ramas. Se observan múltiples defectos de llene en el árbol arterial pulmonar compatibles con trombos, en la rama para el lóbulo inferior izquierdo, en la rama interlobar derecha y subsegmentarios basales derechos. Se asocian a opacidades basales izquierdas, cuneiformes y de base pleural, que pueden corresponder a infartos pulmonares. Bandas atelectásicas bibasales. Tronco de la arteria pulmonar de 33 mm de diámetro. Cámaras cardiacas de tamaño conservado, con relación VD/VI < 1. Grandes vasos mediastínicos sin alteraciones. No se observan linfonodos mediastínicos aumentados de tamaño. Superficies pleurales y pericardio sin alteraciones. Árbol traqueo-bronquial principal permeable. Esqueleto torácico sin lesiones.
Impresión diagnóstica: Tromboembolismo pulmonar bilateral de aspecto reciente, asociado a dilatación de la arteria pulmonar como marcador de sobrecarga derecha. Opacidades basales izquierdas, pueden corresponder a hemorragia o infartos pulmonares.